TOMOGRAFÍA COMPUTADA DE TÓRAX

DESCRIPCIÓN DE HALLAZGOS:
Examen técnicamente adecuado, con buena opacificación de la arteria pulmonar y sus ramas. No se observan defectos de llene en el árbol arterial pulmonar compatibles con trombos. Tronco de la arteria pulmonar de 37 mm de diámetro, de menor magnitud que el examen anterior. Corazón levemente aumentado de tamaño, con relación VD/VI < 1. Grandes vasos mediastínicos sin alteraciones significativas. Ateromatosis cálcica aórtica y de vasos supraaórticos. No se observan linfonodos mediastínicos aumentados de tamaño. Superficies pleurales y pericardio sin alteraciones. Árbol traqueo-bronquial principal permeable. No se observan focos de condensación. Atelectasias subsegmentarias bibasales y del lóbulo medio. Severa escoliosis de la columna dorsal, de convexidad derecha, con marcada rotación de los cuerpos vertebrales y desplazamiento de estructuras mediastínicas y abdominales hacia la derecha. Elementos de fijación a nivel de la columna dorsal. Dispositivo marcapasos en la región pectoral izquierda y electrodos en VD y AD.

IMPRESIÓN:
Examen sin evidencias de tromboembolismo pulmonar. Dilatación del tronco de la arteria pulmonar, de menor magnitud que en estudio previo, compatible con hipertensión pulmonar. Atelectasias subsegmentarias bibasales y del lóbulo medio. Cardiomegalia leve. Ateromatosis calcificada aórtica y de vasos supraaórticos. Severa escoliosis de la columna dorsal con material de fijación.